Informe de TC de tórax

Hallazgos:
Árbol traqueo-bronquial principal permeable. Impactaciones mucosas en bronquios distales del lóbulo inferior izquierdo. No se observan nódulos ni focos de condensación. Superficies pleurales y pericardio sin alteraciones. Corazón con discreta dilatación de las cámaras izquierdas. Grandes vasos mediastínicos de trayecto y calibre normal. No se observan linfonodos mayores a 10 mm. Glándula tiroides con nódulos hipodensos a derecha. No se identifica lesiones óseas de aspecto agresivo.

Impresión:
Examen sin evidencia de diseminación torácica. Nódulos tiroideos a derecha.